Informe de TC de tórax

Descripción de hallazgos:
Árbol traqueo-bronquial principal permeable. Pulmones adecuadamente insuflados, sin imágenes de condensación. Nódulo subpleural de 7 mm en el segmento posterior del lóbulo inferior derecho. Superficies pleurales y pericardio sin alteraciones. Corazón de tamaño normal. Grandes vasos mediastínicos de trayecto y calibre normales. No se observan linfonodos mediastínicos aumentados de tamaño. En estudio con ventana ósea no se identifican lesiones óseas traumáticas ni destructivas.

Impresión:
Nódulo pulmonar derecho de naturaleza indeterminada.